Informe de TC de tórax
Descripción de hallazgos: Tráquea y bronquios principales permeables. Engrosamiento de las paredes bronquiales con algunos tapones mucosos principalmente en bronquios subsegmentarios de lóbulos inferiores. No se observa imágenes de condensación. Algunos pequeños nódulos pulmonares, los de mayor tamaño de hasta 6 y 3 mm en el segmento anterior del lóbulo superior derecho (imagen 112) y otros en el lóbulo superior izquierdo (imagen 102) respectivamente. Leve derrame pleural derecho y tenue opacidad en vidrio esmerilado en el lóbulo inferior derecho, posiblemente por hipoinsuflación Finas atelectasias bilaterales. Pericardio sin alteraciones Placas hipodensas parcialmente calcificadas en aorta, en su mayoría en arco y porción descendente, y en vasos supraaórticos. Calcificaciones en plano valvular aórtico. Aumento de calibre del tronco de la arteria pulmonar, que mide 43 mm. Corazón aumentado de tamaño, con dilatación auricular derecha. No se observan linfonodos mediastínicos mayores de 10 mm. Linfonodo calcificado paratraqueal inferior derecho. Esqueleto torácico sin lesiones traumáticas ni infiltrativas evidentes. Lesión esclerótica en elementos posteriores de una vértebra dorsal baja (1110 UH), que posiblemente corresponde a un foco de enostosis. Pequeña hernia hiatal por deslizamiento.
Impresión diagnóstica: Pequeños nódulos pulmonares de naturaleza indeterminada. Derrame pleural derecho leve. Dilatación del tronco arterial pulmonar. Cardiomegalia, con dilatación auricular derecha. Ateromatosis aórtica y de vasos supraaórticos Hernia hiatal.